TOMOGRAFÍA COMPUTADA DE TÓRAX

HALLAZGOS:
Tráquea y bronquios principales permeables. Nódulo sólido de 3 mm localizado en el segmento basal anterior del lóbulo inferior derecho (Imagen 216). Banda atelectásica basal posterior derecha. No se observan focos de condensación ni otros nódulos pulmonares. No se identifica derrame pleural. Pericardio sin altaraciones. Corazón de tamaño aumentado. Leve derrame pericárdico. Grandes vasos mediastínicos permeables y de calibre conservado. Ateromatosis aórtica parcialmente calcificada. No se observan linfonodos mediastínicos mayores de 10mm. Nódulo tiroideo derecho de 38 mm. No se observan lesiones óseas traumáticas ni destructivas. Fracturas costales antiguas.

IMPRESIÓN:
Pequeño nódulo sólido del lóbulo inferior derecho, indeterminado. Leve derrame pericárdico. Nódulo tiroideo. Ateromatosis aórtica.